Tomografía computada de tórax
Hallazgos: Examen con artefacto de movimiento lo que limita la calidad de la imagen. Árbol traqueo-bronquial principal permeable. Focos de condensación bilateral hacia los segmentos basales de ambos campos pulmonares. Bandas atelectásicas en el segmento apico posterior del LSI y en el lóbulo medio. Opacidades en vidrio esmerilado en segmento apicoposterior del LSI, língula y lóbulo medio. Superficies pleurales y pericardio sin alteraciones. Corazón de tamaño normal. Ateromatosis aórtica. Grandes vasos mediastínicos de trayecto y calibre normales. Dilatación aneurismática de aorta ascendente mide hasta 43 mm. No se observan linfonodos mediastínicos aumentados de tamaño. Esqueleto torácico sin lesiones de aspecto agresivas. Gastrostomía bien situada.
Impresión: Focos de condensación bibasales y opacidades en vidrio esmerilado, inespecíficas. Pueden ser de origen infecioso o atelectásico. Ateromatosis aórtica. Dilatación aneurismática de aorta ascendente.